Tomografía computada de tórax
Hallazgos: Árbol traqueo-bronquial principal permeable. Divertículo traqueal posterolateral derecho. Leve enfisema centrolobulillar y substancial paraseptal bilateral. Focos de condensación periférica en ambos lóbulos inferiores. Bandas parenquimatosas subpleurales y bronquiectasias por tracción bibasales. Leve derrame pleural derecho. Pericardio sin alteraciones. Corazón de tamaño normal. Ateromatosis coronaria. Grandes vasos mediastínicos de calibre normal. No se identifican linfonodos mediastínicos mayores a 10 mm. Leve espondilosis dorsal. Esqueleto torácico sin lesiones traumáticas ni de aspecto agresivo. Vesicular sobredistendida y de pared engrosada que se asocia a cambios inflamatorios del tejido adiposo perivesicular.
Impresión: Hallazgos con patrón indeterminado para neumonía por COVID-19. Signos de colecistitis aguda. Se sugiere correlacionar con clínica y eventualmente caracterizar con estudio ecográfico Leve enfisema centrilobulillar y substancial paraseptal bilateral. Leve derrame pleural derecho. Ateromatosis coronaria. Leve espondilosis dorsal.